INFORME DE TC DE TÓRAX
HALLAZGOS: Vía aérea principal permeable. No se observa foco de condensación. Bandas atelectásicas basales izquierdas. En segmento superior de lóbulo inferior derecho se observa nódulo sólido de 3 mm de diámetro de naturaleza indeterminada (imagen 181) y otro nódulo calcificado de 3 mm de diámetro. Contornos pleurales y pericárdicos sin alteraciones. No se identifica derrame pleural. Corazón de tamaño conservado. No se observa derrame pericárdico. Grandes vasos mediastínicos de calibre y trayecto conservado. No se observa un linfoma oídos mediastínicos mayores a 10 mm de diámetro. Se observa fractura esternal alineada, con callo óseo. Fractura en consolidación del noveno arco costal anterolateral derecho. En lóbulo tiroideo izquierdo se observa nódulo tiroideo de 5 mm de diámetro.
IMPRESIÓN DIAGNÓSTICA: Fracturas esternal y costal no recientes. Nódulo tiroideo izquierdo.